Hallazgos: Árbol tráqueo-bronquial principal permeable. No se observan imágenes de condensación ni nódulos sospechosos. Opacidades pleuroparenquimatosas en el segmento anterior del lóbulo superior derecho por cambios actínicos, sin cambios. No se observa derrame pleural. Grandes vasos mediastínicos de trayecto y calibre normal. Placas ateromatosas mixtas predominantemente hipodensas aórticas. Corazón de tamaño normal. No se observa linfonodos mediastínicos aumentados de tamaño. No se observan lesiones traumáticas ni destructivas en el esqueleto torácico. Cambios degenerativos a la columna dorsal, con aumento de su cifosis. Cambios postquirúrgicos de mastectomía derecha. Reservorio de quimioterapia en región pectoral izquierda, con extremo distal del catéter en la aurícula derecha. Pequeña hernia hiatal.
Impresión diagnóstica: Estudio sin evidencia de diseminación torácica de primario conocido. Cambios actínicos en el lóbulo superior derecho, sin cambios. Ateromatosis aórtica.